TOMOGRAFÍA COMPUTADA DE TÓRAX
DESCRIPCIÓN DE HALLAZGOS: Vía aérea principal permeable. Dilatación bronquial cilíndrica en lóbulo medio, língula y lóbulos inferiores. No se identifica focos de condensación ni nódulos sospechosos. Pequeño nódulo de 3 mm en el segmento anterior del lóbulo superior izquierdo (imagen 114). Tampoco hallazgos sugerentes de enfermedad pulmonar intersticial. No se observa derrame pleural ni pericárdico. No se observa linfonodos mediastínicas ni hiliares mayores de 10 mm. Grandes vasos mediastínicos de calibre normal. Tronco arterial pulmonar de 28 mm. Ateromatosis cálcica aórtica, de vasos supraaórticos y coronarias. Corazón de tamaño normal. Cambios degenerativos glenohumerales izquierdos. No se observa lesiones óseas de aspecto agresivo. Clips metálicos en lecho vesicular.
IMPRESIÓN DIAGNÓSTICA: Bronquiectasias bilaterales. Ateromatosis aórtica, de vasos supraaórticos y coronaria.